Antecedentes: Enfermedad mixta del tejido conectivo. Nódulo pulmonar. Vidrio esmerilado. Control.
Hallazgos: El nóulo pulmonar del lóbulo inferior derecho persiste sin variaciones significativas al comparar con estudio anterior, mide 7 mm (imagen 139). No han aparecido otros nódulos. Pequeños nódulos cisurales descritos previamente. Persiste un aumento atenuación en vidrio esmerilado bilateral de predominio superior y leve engrosamiento septal interlobulillar en la regiones apicales, sin cambios significativos. No se observa panalización, bronquiectasias por tracción o retículo. Escasas imágenes de enfisema de las regiones apicales. Superficies pleurales sin engrosamientos o derrame. Aorta torácica y arteria pulmonar de calibre conservado. El tronco de la arteria pulmonar mide 24 mm. Corazón de tamaño normal. No se observan adenopatías hiliares o mediastínicas. Estructura ósea sin lesiones destructivas o infiltrativas.
Impresión diagnóstica: Nódulo pulmonar derecho sin cambios. Vidrio esmerilado de predominio superior bilateral inespecífico, sin cambios al comparar con estudios previos.